Informe de TC de tórax

Hallazgos:
No se observan condensaciones. En el pulmón izquierdo se observa un nódulo en el LS de 3 mm (imagen 45/Serie 1) y otro en el inferior también de 3 mm (im 61/Se 1) Superficies pleurales lisas. Atelectasia parcial del segmento medial del lóbulo medio y del segmento inferior de la língula. Atelectasias subsegmentarias bibasales y en el ápice derecho. Corazón de tamaño normal. Derrame pericárdico laminar. Tronco de la arteria pulmonar aumentada de calibre, mide 45 mm. Aorta ascendente aumentada de calibre, mide 47 mm. Placas de ateromas calcificadas en arco aórtico, plano valvular aórtico y arteria descendente y circunfleja. Linfonodo paratraqueal inferior derecho aumentado de tamaño, mide 15 mm. Esqueleto óseo sin alteraciones.

Impresión diagnóstica:
Pequeños nódulos pulmonares izquierdos de naturaleza indeterminada. Dilatación de la arteria pulmonar. Dilatación de la aorta ascendente. Valvulopatía aórtica. Derrame pericárdico laminar. Adenopatía paratraqueal inferior derecha.